TC DE TÓRAX
HALLAZGOS: Cambios postquirúrgicos de decorticación pleural izquierda. Vía aérea principal permeable, con algunas secreciones traqueales. Traqueostomía bien posicionada. Ha aumentado la condensación-atelectasia del lóbulo inferior izquierdo. Ha aumentado el derrame pleural en la base del hemitórax izquierdo multiloculado, tanto en su componente hídrico como aéreo, actualmente con espesor máximo de 50 mm en la base (previo 35 mm). Persiste engrosamiento difuso y realce pleural, mejor definido en este control. La colección pleural se extiende a la pared torácica lateral, menor que en estudio previo. Leve disminución del derrame pleural derecho loculado. Se han retirado los tubos de drenaje pleurales, con cambios inflamatorios de las partes blandas en sus trayectos previos. Se ha retirado la vía venosa central yugular derecha ,persiste sin cambios de posición el catéter venoso central de inserción periférica. Leve aumento de tamaño de las adenopatías mediastínicas, la mayor paratraqueal inferior derecha de 11 mm. Sonda enteral sin cambio de posición. Resto sin cambios significativos.
IMPRESIÓN: Aumento de tamaño del hidroneumotórax izquierdo multitabicado. Leve disminución del derrame loculado a derecha.